Descripción de hallazgos:
Tráquea y bronquios principales permeables, tubo traqueal con extremo distal bien posicionado. Leve cantidad de secreciones en bronquio fuente derecho. Derrame pleural bilateral de leve cuantía. Signos de impactación mucosa bronquial en lóbulo inferior derecho. Corazón aumentado de tamaño. No observo derrame pericárdico. La aorta torácica muestra ateromatosis parietal importante con algunas placas ulceradas en la aorta descendente. Sonda enteral por esófago torácico con extremo distal dirigido al abdomen. Linfonodo calcificado en el hilio pulmonar derecho.

Impresión:
Cardiomegalia. Derrame pleural bilateral. Ateromatosis de la aorta con predominio de la aorta descendente. Impactación mucosa en bronquios de lóbulo inferior derecho.